TOMOGRAFÍA COMPUTADA DE TÓRAX

HALLAZGOS:
Aorta de trayecto elongado, con algunas calcificaciones parietales, no estenóticas, en su trayecto. Arterias iliacas comunes, iliacas internas e iliacas externas permeables y de calibre conservado. Leve dilatación aneurismática de la emergencia del tronco celiaco, con irregularidades endoluminales, que impresionan por flujo, sus ramas hepática común, gástrica izquierda y esplénica están permeables, sin alteraciones. Arterias mesentérica superior, de trayecto y calibre normales. Arteria mesentérica inferior permeable. Arteria renal izquierda sin alteraciones evidentes. Se identifica extenso trombo en la vena cava inferior, que se extiende desde la aurícula derecha la unión con la vena renal, con realce en fase arterial. Eje porto-espleno-mesentérico permeable. Venas iliacas comunes, iliacas internas e iliacas externas permeables, de calibre y trayecto normales. No se observan defectos de llene endovasculares en el árbol arterial pulmonar compatibles con trombos. Tronco de la arteria pulmonar de 24 mm de diámetro. Relación VD/VI < 1. Ambos valores en rango normal. Grandes vasos mediastínicos sin alteraciones. Se identifican algunas calcificaciones coronarias. Linfonodos mediastínicos de tamaño normal. Corazón de tamaño normal. No se observa derrame pleural. Árbol traqueo-bronquial principal permeable. Pulmones adecuadamente insuflados, sin imágenes de condensación ni nódulos. Hígado de forma y tamaño, con disminución difusa de la densidad hepática, no se visualizan lesiones focales. Vía biliar intra y extrahepática de calibre normal. Vesícula biliar distendida, de pared fina, con múltiples cálculos en su interior. Páncreas, bazo, riñones y glándulas suprarrenales de forma y tamaño normales. No se identifica riñón derecho. El riñón izquierdo está normosituado, es de forma, tamaño y grosor parenquimatoso normal, identificándose un quiste de 14 mm en el tercio superior. No se observa nefrolitiasis ni colecciones perirrenales. Vejiga poco distendida, de contenido hipodenso. Próstata de tamaño aumentado, mide hasta 60 mm de diámetro mayor. Estómago poco distendido, de pared no evaluable. Intestino delgado y colon de disposición y calibre normales. El ángulo hepático del colon ocupa el lecho renal derecho, sin alteraciones evidentes. No se observa líquido peritoneal ni linfonodos retroperitoneales mayores a 10 mm. Pequeña hernia inguino escrotal izquierda, con contenido graso, sin signos de complicación.

IMPRESIÓN:
Extenso trombo de la vena cava inferior, que realza en fase arterial, lo que es compatible con origen tumoral. Leve dilatación anurismática de la emergencia del tronco celiaco. Aumento del tamaño prostático. Esteatosis hepática difusa. Colelitiasis. Pequeña hernia inguino escrotal izquierda, con contenido graso, sin signos de complicación. Quiste renal izquierdo.